Tomografía computada de tórax
Hallazgos: Examen técnicamente adecuado, con buena opacificación de la arteria pulmonar y sus ramas. No se observan defectos de llene en el árbol arterial sugerente de trombos. Tronco de la arteria pulmonar de calibre aumentado, mide 32 mm. El resto de los grandes vasos mediastínicos sin alteraciones. Placas de ateroma cálcicas aorta coronarias. Cardiomegalia global, con relación VD/VI < 1. No se observa derrame pericárdico. No se observan linfonodos mediastínicos aumentados de tamaño. No se observa derrame pleural. Árbol traqueo-bronquial principal permeable. Engrosamiento peribronquial en ambos lóbulos inferiores. Retículo subpleural de predominio en el aspecto posterior de ambas bases pulmonares, y algunas opacidades nodulares centrolobulillares periféricas. No se observan focos de condensación ni nódulos sospechosos. No se observa lesiones óseas destructivas. Lesión hipodensa en el lóbulo hepático izquierdo de 16 mm, indeterminada.
Impresión: Examen negativo para tromboembolismo pulmonar. Opacidades nodulares periféricas bibasales asocia engrosamiento peribronquial de lóbulos inferiores que puede tener contexto de bronquiolitis infecciosa. Cardiomegalia global. Ateromatosis aortocoronaria. Lesión hipodensa en lóbulo hepático izquierdo, indeterminada.